HALLAZGOS:
Árbol traqueobronquial principal permeable. Pulmones insuflados, de volumen y arquitectura conservados, nódulo de 7 mm en lóbulo inferior izquierdo (imagen 140) que no ha variado significativamente. No observo nuevos nódulos pulmonares. Corazón y grandes vasos mediastino de calibre y trayecto normal. Adenopatía supraclavicular izquierda de 18 mm (imagen 36), que no ha variado significativamente. Aorta torácica y arteria pulmonar de calibre normal, en presente control no se reconoce defectos en la arteria pulmonar. No observo lesiones óseas destructivas. No hay derrame pleural ni pericárdico.

IMPRESIÓN DIAGNÓSTICA:
Control de neoplasia diseminada, nódulo pulmonar y adenopatía supraclavicular izquierda que no han variado respecto a tomografía previa disponible.